Tomografía computada de tórax
Descripción de hallazgos: Árbol traqueobronquial principal permeable. Múltiples focos de vidrio esmerilado bilaterales, parcheados, con distribución periférica y algunos con morfología redondedada, en todos los lóbulos pulmonare con predominio hacia las bases. Se observan además focos de condensación en amabas bases. No se observan nódulos pulmonares de aspecto sospechoso. Superficies pleurales y pericardio sin alteraciones. Corazón de tamaño normal. Grandes vasos mediastínicos de trayecto de calibre normal. No se identifican linfonodos mediastínicos mayores de 10 mm. No se observan lesiones óseas de aspecto todo agresivo. Segmento visible del abdomen se observan signos de esteatosis hepática.
Impresión diagnóstica: Múltiples focos de vidrio esmerilado y condensaciones bilaterales, con patrón clínico para COVID. Esteatosis hepática.